TC DE TÓRAX

DESCRIPCIÓN DE HALLAZGOS:
Árbol tráqueo-bronquial principal permeable. Secreciones en traquea. Grandes vasos mediastínicos de trayecto y calibre normal. Pulmones bien insuflados, sin imágenes de condensación. Nódulo lobulado de 7 mm en segmento superior de LID. Nódulo de 2 mm en segmento apicoposterior de LSI. Nódulo de 2 mm en segmento superior de LII. Nódulo subpleural de 4 mm en segmento lateral de LID. Nódulos calcificados en LSD de aspecto benigno. Banda atelectásica basal derecha. No se observa derrame pleural. No se observa linfonodos mediastínicos aumentados de tamaño. Corazón de tamaño normal. Nódulos tiroideos, algunos calcificados, el mayor de 14 mm en lóbulo de izquierdo. Cambios degenerativos en columna dorsal.

IMPRESIÓN:
Nódulos pulmonares de naturaleza indeterminada. Atelectasia subsegmentaria basal derecha Nódulos tiroideos.